Tomografía computada de tórax

Hallazgos:
Árbol traqueo-bronquial principal permeable. Pulmones sin imágenes de condensación, no han aparecido nódulos mayores de 5 mm. Atelectasias en banda del lóbulo inferior derecho. Enfisema paraseptal de predominio en lóbulos superiores leve. Superficies pleurales y pericardio sin alteraciones. Corazón de tamaño normal. Grandes vasos mediastínicos de calibre y trayecto normales, ateromatosis aortica calcificada. No se observa linfonodos mediastínicos mayores de 10 mm. Espondilosis dorsal leve. Esqueleto torácico sin lesiones traumáticas ni infiltrativas.

Impresión diagnóstica:
Examen sin hallazgos sugerentes de diseminación torácica. Enfisema pulmonar leve. Ateromatosis aórtica calcificada.